TOMOGRAFÍA COMPUTADA DE TÓRAX

HALLAZGOS:
Examen técnicamente adecuado, con buena opacificación de la arteria pulmonar y sus ramas. No se observan defectos de llene en el árbol arterial pulmonar compatible con trombos. Tronco de la arteria pulmonar de 22 mm de diámetro. Cámaras cardíacas de tamaño conservado con relación ventrículo derecho/ventrículo izquierdo menor a uno. Calcificaciones coronarias. Arco aórtico, aorta descendente y vasos supraaórticos con calcificaciones parietales. No se observan linfonodos mediastínicos aumentados de tamaño. Superficies pleurales y pericardio sin alteraciones. Tráquea de trayecto sinuoso, permeable. Enfisema centrolobulillar y paraseptal de predominio de lóbulos superiores que generan bulas subpleurales. Nódulos (2) en el segmento superior del lóbulo inferior derecho en relación a la cisura mayor, sugerentes de linfonodos intrapulmonares (imagen 188 y 193). Nódulo en segmento apical del lóbulo superior derecho de 4 mm, subpleural (imagen 55). Nódulo de 5 mm en segmento superior del lóbulo inferior izquierdo (imagen 177). Esqueleto torácico sin lesiones traumáticas ni infiltrativas evidentes. Hernia hiatal por deslizamiento.

IMPRESIÓN DIAGNÓSTICA:
Examen sin evidencias de tromboembolismo pulmonar. Nódulos pulmonares de tipo indeterminado. Enfisema pulmonar moderado. Ateromatosis aortica, coronaria y de troncos supraaórticos. Hernia hiatal.